TOMOGRAFÍA COMPUTADA DE TÓRAX
HALLAZGOS: Buena opacificación de la arteria pulmonar y sus ramas. No se observa defectos de llene en el árbol arterial pulmonar compatibles con trombos de tipo agudo ni crónico. Tronco de la arteria pulmonar de calibre normal, mide 23 mm de diámetro. Corazón aumentado tamaño, relación VD / VI <1, con aumento de tamaño de la aurícula izquierda. Prótesis valvular aórtica. Calcificación coronaria. Dilatación aneurismática de la aorta ascendente, mide 43 mm de diámetro. Calcificación severa del arco aórtico y moderada de segmento descendente aorta torácica y de vasos supraaórticos. Disminución de calibre de las venas yugular interna y braquiocefálica izquierdas, con desarrollo de abundante circulación lateral mediastínica superior y de la pared torácica. Marcapasos en pared torácica superior izquierda, electrodo en la orejuela izquierda y la región apical del VD. Tráquea y bronquios principales permeables. Tenue vidrio esmerilado subpleurales bibasal, algo mayor a izquierda, sin panalización. No se observa imagen de condensación ni nódulos pulmonares mayores a 5 mm. Superficie pleural y pericardio sin alteraciones. Linfonodos mediastínicos paratraqueales de tamaño conservado. Leve disminución de tamaño de las adenopatías axilares izquierdas. Acuñamiento anterior del cuerpo vertebral de T11 y leve acuñamiento de L1, sin cambios. Alambres de esternotomía continuos. Hígado cirrótico, con signos de hipertensión portal. Prótesis biliar.
IMPRESIÓN: Examen sin evidencia de tromboembolismo pulmonar. Dilatación de la aorta ascendente. Signos de trombosis venosa crónica yugular interna y braquiocefálica izquierda. Cardiomegalia leve. Ateromatosis cálcica aórtica, coronaria y de vasos supraaórticos. Daño hepático crónico.